Antecedentes clínicos:
Cáncer de próstata, respuesta a tratamiento con quimioterapia. Se compara con examen de abril de 2018.

Descripción de hallazgos:
Vía aérea principal permeable. Leve dilatación bronquiolar en el segmento basal posterior del lóbulo inferior derecho, con contenido hipodenso y algunas calcificaciones. Pequeños nódulos de 3 mm en la língula y en el segmento posterior del lóbulo superior derecho, sin variaciones. No se observa focos de condensación ni derrame pleural. Grandes vasos mediastínicos permeables. Dilatación del tronco arteria pulmonar, mide 45 mm. Corazón con aumento de tamaño de cámaras cardíacas derechas, no se observa derrame pericárdico. No se identifica adenopatías mediastínicas. Lesiones escleróticas en el esqueleto torácico, las de mayor tamaño en los cuerpos vertebrales, también estables. No se observa fracturas. Pequeña calcificación en el lóbulo tiroideo derecho .

Impresión:
Pequeños nódulos pulmonares de naturaleza indeterminada, estables. Signos de hipertensión pulmonar. Compromiso osteoblástico difuso compatible con implantes secundarios de primario prostático.